HALLAZGOS: Moderado ascenso diafragmático. Vía aérea principal permeable. Tubo traqueal a 50 mm de la carina. Atelectasia de los lóbulos inferiores. No se observa nódulos pulmonares sospechosos. Derrame pleural izquierdo leve. No se observa neumotórax. Disección de aorta descendente, con trombosis parcial del falso lumen desde el nivel de la arteria pulmonar izquierda hacia caudal, con paso del medio contraste al lumen falso desde aproximadamente el nivel del origen del tronco celíaco sin cambios significativos respecto a tomografía de abdomen y pelvis del 26 de noviembre de 2015. Corazón de tamaño normal. Catéter central derecho con extremo distal en aurícula derecha. Linfonodos mediastínicos de tamaño normal. Sonda enteral avanzada abdomen. Esqueleto torácico sin lesiones destructivas.
IMPRESIÓN: Atelectasia de los lóbulos inferiores. Derrame pleural izquierdo leve. Disección aórtica tipo B según lo descrito, sin cambios significativos.